TOMOGRAFÍA COMPUTADA DE TÓRAX

DESCRIPCIÓN DE HALLAZGOS:
Vía aérea principal permeable. No se observa imágenes de condensación. Nódulo de 3 mm en el segmento ápicoposterior del lóbulo superior izquierdo, sin cambios. No se observa derrame pleural ni neumotórax. Grandes vasos mediastínicos de trayecto y calibre normales. Corazón de tamaño normal. No se observa linfonodos mediastínicos aumentados de tamaño. Pequeña imagen nodular hipodensa en lóbulo tiroídeo izquierdo de 5 mm.

IMPRESIÓN:
Nódulo pulmonar izquierdo estable en tamaño.